TC de tórax

Descripción de hallazgos:
Árbol traqueobronquial de calibre normal, permeables. Vasos supraaórticos de configuración habitual y calibre conservado. Calcificaciones aisladas en la aorta ascendente y descendente. Tronco de arteria pulmonar permeable, de calibre normal. No se observan linfonodos mediastínicos mayores a 10 mm. No se identifican imágenes sugerentes de nódulos ni condensaciones. Banda atelectasica en el segmento medial del lobulo medio. No se observa signos de derrame pleural ni neumotórax. Disminución de volumen del pulmón derecho por ascenso importante de la cúpula diafragmática (se estima en 1370 ml ). Pulmón izquierdo de volumen en rangos normales (1691 ml). Imágenes de enfisema centrolobulillar en lóbulos superiores en forma bilateral más marcado a derecha.

Impresión:
Enfisema centrolobulillar de los segmentos superiores más marcado a derecha. Ateromatosis aórtica. Ascenso de la cúpula diafragmática derecha ¿parálisis frénica?